Hallazgos:
Vía aérea principal permeable, leve dilatación bronquial en las bases. No se observa focos de condensación ni nódulos pulmonares sospechosos. Nódulo completamente calcificado en el lóbulo inferior izquierdo, benigno. Engrosamiento septal liso difuso bilateral asociado tenue vidrio esmerilado parchado. No se identifica cambios fibróticos pulmonares. No se observa derrame pleural. Grandes vasos mediastínicos de calibre normal, con calcificaciones parietales aórticas y en los troncos supraaórticos. Corazón de tamaño conservado. Extensas calcificaciones en el anillo mitral y calcificaciones en el trayecto de las arterias coronarias. No se observa derrame pericárdico. Linfonodos mediastínicos de tamaño conservado. Linfonodos axilares derechos levemente aumentados de tamaño hasta 15 mm. Nódulos tiroideos hipodensos en el istmo y en el lóbulo izquierdo, este último con algunas calcificaciones gruesas, mide aproximadamente 20 mm. Esqueleto torácico sin lesiones traumáticas o infiltrativas. Cambios quirúrgicos de esófago - entero anastomosis. Moderada cantidad de líquido libre peritoneal.

Impresión:
Compromiso intersticial difuso no fibrosante, que puede corresponder a edema pulmonar. Ateromatosis aortocoronaria. Ascitis moderada. Nódulos tiroideos. Pequeñas adenopatías axilares derechas, inespecíficas.